Hallazgos: Compromiso pulmonar difuso caracterizado por opacidad reticular fina, algunos quistes subpleurales, sin franca panalización, que se distribuye con predominio periférico y basal en ambos campos. Escasos lobulillos hiperlúcidos hacia los lóbulos inferiores. Ganglios calcificados en ubicación paratraqueal inferior. Arteria pulmonar aumentada de calibre, mide 32 mm. Aorta torácica de calibre normal con calcificación del arco. No observo derrame pleural ni pericárdico. Corazón de tamaño normal. Calcificaciones en arterias coronarias. Fracturas de aspecto antiguo de arcos costales anteriores derechos.
Impresión: Enfermedad pulmonar difusa fibrosa, con patrón de posible UIP. Ateromatosis aortocoronaria.